TC de tórax
Descripción de hallazgos: Árbol tráqueo-bronquial principal permeable. Grandes vasos mediastínicos de trayecto y calibre normal. Tronco de la arteria pulmonar mide 25mm. Pulmones sin imágenes de condensación. Atelectasia subsegmentaria basal izquierda. Nódulo sólido en el segmento superior del lóbulo inferior izquierdo de 5mm. Nódulos subpleurales bilaterales, poligonales de hasta 4mm y otros intraparenquimatosos, el de mayor tamaño a derecha en el segmento lateral del lóbulo medio de 4mm. No se observa derrame pleural ni neumotórax. No se observa linfonodos mediastínicos aumentados de tamaño. Corazón de tamaño normal. No se observa derrame pericárdico. En ventana ósea, no se identifican lesiones infiltrativas ni traumáticas.
Impresión: Pequeños nódulos pulmonares inespecíficos.